Hallazgos:
Examen técnicamente adecuado, con buena opacificación de la arteria pulmonar y sus ramas. Se aprecia defectos de llene compatibles con trombos en la rama para el lóbulo superior izquierdo y língula. Han aumentado los focos de condensación peribroncovasculares y áreas de vidrio esmerilado en lóbulos superiores, con extensión hacia los hilios, persistiendo disminución de calibre de vasos sanguíneos. También ha aparecido focos de condensación en lóbulos inferiores, de predominio derecho. Tronco de la arteria pulmonar de 28 mm de diámetro. Cámaras cardiacas de tamaño conservado, con relación VD/VI < 1. Aorta torácica de calibre normal, permeable. Persiste el derrame pleural bilateral y pericárdico, de similar cuantía que en estudio previo. Tráquea y bronquios principales permeables. Sonda enteral avanzada bajo diafragma. Tubo endotraqueal a 40 mm de la carina. Catéter yugular derecho con extremo distal en vena cava superior, sin cambios. El resto del estudio no muestra cambios significativos.

Impresión:
Tromboembolismo pulmonar en las ramas de la arteria pulmonar para el lóbulo superior izquierdo y língula. Aumento de los focos de condensación de lóbulos superiores y aparición de foco de condensación en lóbulos inferiores, probablemente en contexto inflamatorio -infeccioso.